TOMOGRAFÍA COMPUTADA DE TÓRAX
DESCRIPCIÓN DE HALLAZGOS: En la aorta ascendente se observan un aparente engrosamiento parietal, relativamente concéntrico, con densidad aumentada, de hasta 70 UH compatible con un hematoma intramural que se extiende desde la raíz aórtica adyacente a nacimiento de arterias coronarias hasta el nacimiento del tronco braquiocefálico derecho. Hacía anterior se observa un saliente perfil con una pequeña laguna en el espesor de la pared y con un cuello angosto, de 2-3 mm. que corresponde a una rotura intimal. Leve derrame pericárdico, de hasta 6 mm de grosor, también con aumento de densidad con aspecto de un hemopericardio. Infiltración de los planos adiposos del mediastino más evidente en la región subaórtica, con aspecto de un hematoma extendido en superficie y signos de extravasación con pequeñas lagunas de contraste en los cortes tardíos. Corazón de tamaño normal. No se observa disección de arterias coronarias. Dilatación aneurismática en el tercio medio de la CD. Arteria pulmonar de calibre conservado sin evidencia de trombos. En el cayado aórtico y aorta descendente se observan con placas de ateroma, calibre conservado, sin evidencias de hematoma o disección. No se observan linfonodos mediastínicos aumentados de tamaño. Superficies pleurales y pericardio sin alteraciones. Árbol traqueo-bronquial principal permeable. Engrosamiento peribronquial. Enfisema de predominio paraseptal bilateral en tercio medio y ápices pulmonares. Nódulos pulmonares de 4 mm en segmento apical del lóbulo superior derecho (imagen 26), dos nódulos de 4 y 5 mm segmento superior del lóbulo inferior derecho (imágenes 65 y 59, respectivamente), y nódulo de 6 mm en segmento basal posterior del lóbulo inferior izquierdo (imagen 82). Atelectasia subsegmentaria basal derecha. Esqueleto torácico sin lesiones traumáticas ni infiltrativas evidentes.
IMPRESIÓN: Compatible con hematoma intramural de aorta ascendente. Hemopericardio. Signos de leve sangramiento mediastinico, activo. Enfisema pulmonar. Pequeños nódulos pulmonares bilaterales inespecíficos.